Descripción de hallazgos: Vía aérea principal permeable. Tubo traqueal con extremo distal a 19 mm de la carina. Atelectasia parcial de los lóbulos inferiores y subsegmentarias de los restantes lóbulos. Leve neumotórax derecho. Leve derrame pleural bilateral, mayor a izquierda. Corazón de tamaño normal, con cambios post recambio valvular aórtico, con edema circundante a la aorta ascendente y arco aórtico. Leve derrame pericárdico. Se ha retirado la prótesis de aorta ascendente. Grandes vasos mediastínicos permeables, de calibre normal. Mínimo neumomediastino. Adenopatías mediastínicas de hasta 16 mm. No se observan lesiones óseas de aspecto agresivo. Marcapasos en el aspecto anterior de la hemipared torácica izquierda con electrodos epicárdicos continuos. Edema y mínimo enfisema de la pared torácica. Alambres de esternotomía continuos. Catéteres yugular y epicutáneo derechos con sus extremos distales en vena cava superior y unión cavoatrial, respectivamente. Ya no se observa el catéter epicutáneo izquierdo. Sonda gástrica con extremo distal en el cuerpo. Tenue hipodensidad cortical renal izquierda que puede ser de origen isquémico.
Impresión diagnóstica: Cambios quirúrgicos debe prótesis valvular aórtica y de aorta ascendente. Leve hidroneumotórax derecho y leve derrame pleural izquierdo. Leve derrame pericárdico. Adenopatías mediastínicas. Atelectasia parcial de los lóbulos inferiores.